TC de tórax

Antecedentes:
Dolor torácico y tos.

Descripción de hallazgos:
Como principal hallazgo examen se observa una masa mediastínica que ocupa principalmente mediastino anterior, de aspecto adenopático, que contacta y rodea las estructuras vasculares, particularmente los tronco braquiocefálicos, vena cava y troncos arteriales supraaórticos, sin evidencias de invasión. Contacta también con la aorta y la tráquea en el mediastino medio. Se asocia a adenopatías mejor definidas en la región cervical inferior de hasta 24 mm de diámetro. Adenopatías paracardíacas de hasta 15 mm. Aorta torácica y arteria pulmonar de calibre conservado. Corazón de tamaño normal. Leve cantidad líquido pericárdico. Tráquea y bronquios permeables, de calibre conservado. Parénquima pulmonar sin focos de condensación ni nódulos sospechosos. Opacidades parenquimatosa aspecto atelectásico la base izquierda. Derrame pleural laminar bilateral. Estructura ósea sin lesiones.

Impresión:
Masa mediastínica con aspecto de corresponder a un linfoma. Adenopatías cervicales inferiores y retrocrurales asociada. Derrame pleural laminar bilateral.